Informe de TC de tórax

Hallazgos:
Árbol tráqueo-bronquial principal permeable. Pulmones bien insuflados, en comparación a examen previo persiste condensación del segmento ápicoposterior y en ambas bases pulmonares, de predominio a derecha, adquiriendo morfológica triangular de base pleural a izquierda. Nódulo subpleural en lóbulo medio y en segmento superior de LII, sin cambios No se observa derrame pleural bilateral. Atelectasias subgmentarias basales bilaterales. Grandes vasos mediastínicos de trayecto y calibre normal. Multiples calcificaciones parietales de la aorta. Linfonodos mediastínicos de tamaño normal. Corazón de tamaño normal Catéter venoso central con extremo distal tronco braquiocefálico.

Impresión:
Condensaciones bibasales, mayor a derecha. Nódulos pulmonares, de naturaleza indeterminada, sin cambios. Atelectasias subsegmentarias basales bilaterales.